TC de tórax

Hallazgos:
Árbol traqueo-bronquial principal permeable. Secuelas de traqueostomía en la pared anterior de la tráquea proximal. Pulmones adecuadamente insuflados, sin imágenes de condensación. Persisten de similares características las escasas opacidades reticulares en la periferia del segmento basal posterior del lóbulo inferior derecho, asociadas a foco de enfisema paraseptal sustancial. Leve enfisema paraseptal en lóbulos superiores. Nódulo pulmonar sólido en el segmento superior del lóbulo inferior derecho, presenta márgenes espiculados y broncograma aéreo, mide hasta 27 mm. Nódulos pulmonares sólidos, de 5 mm (imagen 157) y de 3 mm (imagen 175) en el segmento lateral del lóbulo medio y uno de 6 mm en el segmento basal anteromedial del lóbulo inferior izquierdo (imagen 197). Superficies pleurales y pericardio sin alteraciones. Corazón de tamaño normal. Grandes vasos mediastínicos de trayecto y calibre normales. Ateromatosis cálcica aórtica y coronaria. No se observan linfonodos mediastínicos aumentados de tamaño. Cambios degenerativos de la columna dorsal.

Impresión:
Nódulo pulmonar del lóbulo inferior derecho, sugerente de una lesión neoplásica. Nódulos pulmonares pequeños de naturaleza indeterminada. Enfisema pulmonar y algunos signos de enfermedad pulmonar difusa relacionada a tabaco en el lóbulo inferior derecho. Ateromatosis aortocoronaria.